Informe de TC de tórax

Descripción de hallazgos:
Tráquea y bronquios permeables, de calibre normal. Pequeño tráqueocele. Parénquima pulmonar sin focos de condensación ni nódulos. Signos de enfermedad pulmonar intersticial caracterizado por opacidades lineales e interfases irregularidades de predominio cortical periférico y bronquiectasias por tracción. Estas alteraciones son menos destacadas que en un estudio previo de marzo del 2012. No se observa derrame pleural. Corazón y grandes vasos normales. Arterioesclerosis aórtica. No se observa linfonodos mediastínicos aumentados de tamaño. Pequeño linfonodo en cadena mamaria izquierda de similar tamaño que en estudio anterior. No se observan lesiones óseas destructivas. Linfonodos cervicales inferiores y supraclaviculares aumentados de tamaño.

Impresión:
Signos de enfermedad pulmonar intersticial, menos destacado que en el estudio previo. Linfonodos cervicales inferiores y supraclaviculares aumentados de tamaño.